Informe de TC de tórax

Hallazgos:
Artefacto por movimiento respiratorio, que degrada la calidad de la imagen. Árbol traqueo-bronquial principal permeable. Atelectasias subsegmentarias en segmento ápico-posterior del lóbulo superior izquierdo, en lóbulos inferiores y lóbulo medio. Material de sutura en la periferia de los segmentos superiores de los lóbulos inferiores, asociado a algunas opacidades de aspecto residual. No se observan focos de condensación ni nódulos mayores de 3 mm. Superficies pleurales y pericardio sin alteraciones. Vasos mediastínicos de calibre y trayecto conservado. Ateromatosis cálcica aorto-coronaria y de vasos supraaórticos. Corazón de tamaño conservado. Linfonodos mediastínicos menores de 10 mm, algunos parcialmente calcificados. Cambios degenerativos de columna dorsal y disminución de altura de T12. Fracturas antiguas costales anteriores derechas.

Impresión diagnóstica:
Control de Ca de recto sin signos actuales de diseminación intratorácica de su patología de base. Ateromatosis cálcica aorto-coronaria y de vasos supraaórticos.